TC de tórax
Hallazgos: Disnea, sospecha de Covid. Hallazgos. Artefacto por movimiento respiratorio, mayor en las bases, que disminuye la calidad de imagen. Vía aérea principal permeable con algunas secreciones en el lumen de la tráquea. Bandas atelectásicas bibasales. No se observa focos de vidrio esmerilado ni de condensación. Trazas de enfisema pulmonar centrolobulillar. No se observa derrame pleural ni nódulos pulmonares de carácter sospechoso. Sin lesiones óseas de carácter agresivo. Acentuados cambios degenerativos en columna vertebral, especialmente a nivel cervical. El tronco de la arteria pulmonar dilatado, mide 33 mm. Calcificas parietales aórticas y en troncos supraaórticos. Corazón de tamaño normal, calcificaciones en arterias coronarias, no se observa derrame pericárdico. Hernia hiatal por deslizamiento. No se identificaron adenopatías. Discreta dilatación de vía biliar intrahepática izquierda. Algunos divertículos en la porción visible del colon, sin signos de complicación. Nódulos renales hipodensos de aspecto quístico y un nódulo hiperdenso cortical izquierdo de 7 mm.
Impresión diagnóstica: Sin evidencias de neumonía. Dilatación de la arteria pulmonar. Ateromatosis aortocoronaria. Hernia hiatal.